Descripción de hallazgos:
Árbol traqueo-bronquial principal permeable. Mínimo enfisema paraseptal .No se identifican nódulos sospechosos bandas atelectásicas bibasales mayores a derecha. Superficies pleurales y pericardio sin alteraciones. Corazón de tamaño normal. Grandes vasos mediastínicos de trayecto y calibre normales. Ateromatosis aortocoronaria. No se observan linfonodos mediastínicos aumentados de tamaño. Esqueleto torácico sin lesiones.

Impresión diagnóstica:
Examen negativo para tromboembolismo pulmonar